DESCRIPCIÓN DE HALLAZGOS:
Examen técnicamente adecuado, con buena opacificación de la arteria pulmonar y sus ramas. No se observan defectos de llene en el árbol arterial pulmonar compatibles con trombos. Tronco de la arteria pulmonar de 23 mm de diámetro. Cámaras cardiacas de tamaño conservado, con relación VD/VI < 1. Ateromatosis calcica de arterias coronarias. Pericardio sin aliteraciones Grandes vasos mediastínicos sin alteraciones. Ateromatosis cálcica en el cayado aórtico y aorta descendente No se observan linfonodos mediastínicos aumentados de tamaño. Superficies pleurales Árbol traqueo-bronquial principal permeable. Pulmones presenta en ambos ápices presentan bandas atelectasicas de base pleural, bronquiectasia por tracción y calcificaciones hallazgos que correspondes cambios cicatriciales de probable TBC antigua Nódulo de base pleural de 6 mm en el lóbulo superior izquierdo. Esqueleto torácico sin lesiones traumáticas ni infiltrativas evidentes.Escoliosis dorsal en decúbito de convexidad a derecha Cambios postquirúrgicos de gastrectomía Abundante material fecal en los segmentos visibles del marco colonico, sin dilatación patológica de asas

IMPRESIÓN:
Examen sin evidencias de tromboembolismo pulmonar. Cambios cicatriciales secuelares apicales bilaterales probablemente secuelas TBC Nodulo pulmonar apical izquierdo de naturaleza indeterminada Ateromatosis cálcica aortica y coronario